TC de tórax

Hallazgos:
Tráquea y bronquios principales permeables. Pulmones adecuadamente insuflados. No se observan focos de condensación. Pequeñas atelectasias bi basales. Nódulo del lóbulo superior izquierdo sin cambios . Los nódulos del lóbulo medio y lóbulo inferior derecho (Imagen 79 e Imagen 110) se mantienen de 2 mm y similares características a estudio previo. Pleura y pericardio normales. Corazón de tamaño normal. Grandes vasos mediastinicos de trayecto conservado. El tronco de la arteria pulmonar estaba levemente aumentada de calibre, mide 30 mm. Linfonodos mediastínicos e hiliares de aspecto normal. Esqueleto torácico sin lesiones traumáticas ni infiltrativas evidentes.

Impresión:
Nódulos menores a 4 mm, sin cambios respecto a estudio previo.